TC DE TÓRAX
HALLAZGOS: Válvula aórtica de morfología tricúspide, con moderada calcificación y leve engrosamiento de sus velos. Aorta torácica de calibre normal en todos sus segmentos, con diámetro máximo en aorta ascendente donde mide aproximadamente 33 mm. Presenta múltiples placas ateromatosas, con mayor compromiso de la aorta torácica descendente distal y segmentos abdominales visibles. Estas placas ateromatosas en su mayoría son hipodensas, algunas con calcificaciones concéntricas y de superficie irregular. No se identifican flaps de disección, hematomas intramurales ni ulceras penetrantes en el segmento torácico. Troncos vasculares supraaórticos permeables de calibre conservado, con algunas placas ateromatosas en su origen. El segmento visibles de la aorta abdominal también muestra numerosas placas ateromatosas de similares características y de mayor cuantía, con estenosis cercanas al 50% de lumen vascular. Ramas abdominales de la aorta permeables y con placas ateromatosas, dentro de las cuales se identifica una estenosis significativa en el origen de una arteria renal derecha, posiblemente mayor al 70% de lumen vascular. Las medidas aproximadas de la raíz y aorta torácica son: Anillo: 30 x 25 mm, región sinusal 32 x 33 x 34 mm, unión seno tubular 28 mm, aorta torácica ascendente máximo de 33 mm, aorta torácica ascendente 28 mm y a nivel del diafragma. 27 mm. Tronco de la arteria pulmonar de 29 mm de diámetro. Corazón con signos de crecimiento ventricular izquierdo. Calcificaciones en vasos coronarios. Linfonodos mediastínicos de tamaño conservado. Pericardio sin alteraciones. Leve derrame pleural derecho, con densidad líquida y sin signos de loculación. Placas bilaterales en pleura parietal, parcialmente calcificadas y de predominio anterior bilateral. Placa calcificada en pleura diafragmática izquierda y otras no calcificadas en pleura diafragmática derecha. Árbol traqueo-bronquial principal permeable. Engrosamiento bronquial difuso y trazas de enfisema pulmonar centroacinar. Leve engrosamiento liso septal, que puede ser de origen congestivo. Pulmones sin imágenes de condensación ni nódulos sospechoso mayores de 4 mm. Pequeño granuloma calcificado derecho y banda atelectásica de aspecto cicatricial en lóbulo inferior izquierdo. Esqueleto torácico sin lesiones agresivas evidentes.
IMPRESIÓN: Enfermedad ateromatosa de la aorta torácica y abdominal, identificando una estenosis probablemente significativa del origen de una arteria renal derecha. Calcificaciones en el plano valvular aórtico. Ateromatosis de vasos coronarios. Cardiomegalia, con signos de crecimiento del VI. Algunos signos de congestión pulmonar. Trazas de enfisema pulmonar. Leve derrame pleural derecho y placas pleurales bilaterales parietales y diafragmáticas, sugerentes de exposición a asbesto. Correlacionar con antecedentes clínicos.